Informe de TC de tórax
Hallazgos: Campos pulmonares adecuadamente insuflados. Tráquea y bronquios principales permeables, de calibre conservado. Parénquima pulmonar sin imágenes de condensación. No se observan nódulos pulmonares mayores de 3 mm. No se observa derrame pleural. Grandes vasos mediastínicos de trayecto y calibre conservado. El tronco de la arteria pulmonar mide 22 mm de diámetro, la aorta ascendente 29 mm y la aorta descendente 20 mm de diámetro respectivamente. No se observan linfonodos mediastínicos ni hiliares aumentados de tamaño. Linfonodos axilares bilaterales, el mayor de los cuales mide 8 mm con centro hipodenso a izquierda. Corazón de tamaño normal. Pericardio sin alteraciones. Tiroides de tamaño y densidad conservada. Esqueleto óseo toráxico sin alteraciones. En la región subescapular izquierda se identifica pequeño remanente del lipoma descrito en examen previo, el cual actualmente mide 10 mm de diámetro mayor. No se observan colecciones adyacentes.
Impresión: Control de lipoma subescapular izquierdo operado.